Descripción de hallazgos:
Árbol traqueo-bronquial principal permeable. Bronquio traqueal para el lóbulo superior derecho. No se observa imágenes de condensación. En el segmento basal posterior derecho, en relación a material de sutura, se identifica masa de 41 x 32 x 31 mm, de contornos bien definidos, adyacente a esta masa, se observa otra masa cavitada, con contornos nodulares, de bordes bien definidos, que mide 41 x 40 x 42 mm, marginada por vidrio esmerilado y con calcificaciones, la mayor en su porción dependiente. Ambas masas determinan leve dilatación bronquiolar. Pequeños nódulos satélite de estas masas. Nódulos calcificados en el segmento apicoposterior de LSI, sin cambios. Dos nódulos de 4 mm en el segmento superior del LID (Imagen 145) y en el segmento apical de LSD (Imagen 100), sin cambios. Superficies pleurales y pericardio sin alteraciones. Corazón de tamaño normal. Grandes vasos mediastínicos de trayecto y calibre normales. Ateromatosis cálcica aortocoronaria. No se observa linfonodos media de 10 mm. Lesiones erosivas de márgenes escleróticos en la tabla interna del manubrio y cuerpo esternal distal, inespecíficas, ya estaban presentes en estudio previo. Pequeña hernia hiatal por deslizamiento.

Impresión:
Masas pulmonares basales derechas, una de ellas cavitada, que pueden corresponder a manifestaciones pulmonares de poliangeítis granulomatosa. Pequeños nódulos pulmonares bilaterales, de naturaleza indeterminada, sin cambios. Ateromatosis cálcica aortocoronaria. Hernia hiatal.